Informe de TC de tórax
Antecedentes clínicos: Etetapificación de cáncer de esófago de tercio medio. Se dispone examen previo TC del 11-10-18 para comparar.
Hallazgos: Vía aérea principal permeable. No se visualizan condensaciones pulmonares. Artefacto de movimiento respiratorio, que limita parcialmente la evaluación parenquimatosa, en este contexto no se observan nódulos pulmonares de aspecto sospechoso. Opacidad nodular poligonal de 4 mm en segmento anterior del lóbulo superior derecho (imagen 73), que puede corresponder a linfonodo intrapulmonar, sin cambios. Pericardio fino. No se observa derrame pleural. Corazón de tamaño normal. Grandes vasos mediastínico de calibre normal y permeables. Tronco de la arteria pulmonar 27 mm de diámetro. No se observan adenopatías mediastínicas. Esófago torácico dilatado con contenido líquido aéreo. Esqueleto torácico sin lesiones óseas agresivas.
Impresión: Examen sin evidencia diseminación torácica de primario conocido Dilatación esofágica.